Tomografía computada de tórax

Descripción de hallazgos:
Vía aérea principal permeable, con discreto engrosamiento de las paredes bronquiales. No se observa focos de condensación ni nódulos de morfología sospechosa. Bandas atelectásicas bibasales. No se observa derrame pleural. Superficie pleural lisa. Grandes vasos mediastínicos permeables y de calibre normal. Corazón de tamaño normal. No se observa derrame pericárdico. Reservorio de quimioterapia subcutáneo pectoral derecho con extremo de catéter en vena cava superior. Linfonodo periesofágico de 8 mm, inespecífico. No se observa linfonodos mediastínicos mayores de 10 mm. Disyunción de aspecto secuelar traumático costocondral del cuarto arco derecho. No se observa lesiones óseas infiltrativas.

Impresión:
Sin evidencias de diseminación torácica.